Informe de TC de tórax

Hallazgos:
Árbol traqueo bronquial principal permeable. No se observan focos de condensación. Persisten cuatro nódulos en el lóbulo superior derecho menores a 6 mm, sin cambios con respecto a examen previo. Pequeño nódulo de 3 mm en el segmento antero medial del lóbulo inferior izquierdo, sin cambios. Pequeña banda densa para cisural izquierda sin cambios. No se observan nuevos nódulos. No hay signos de derrame pleural ni neumotórax. Linfonodos mediastínicos de tamaño conservado. Corazón de tamaño normal. Aorta y arteria pulmonar permeables, de calibre conservado. Tiroides de realce algo heterogéneo, que se sugiere estudiar en forma dirigida.

Impresión:
Nódulos pulmonares bilaterales sin cambios con respecto a examen previo.